Tomografía computada de tórax
Descripción de hallazgos: Árbol traqueo-bronquial principal permeable. Opacidades pulmonares reticulares periféricas bilaterales, de predominio basal, asociadas a bronquiolectasias por tracción y escaso vidrio esmerilado. No se observa panalización. No se observan imágenes de condensación. Nódulos sólidos de 4 mm en segmentos anterior del lóbulo superior derecho (imagen 59) y superior del lóbulo inferior derecho (imagen 79). Nódulo de 5 mm en segmento anterior del lóbulo superior derecho (imagen 70). Opacidad nodular periférica de 6 mm en segmento basal anterior del lóbulo inferior derecho (imagen 86). No se observa derrame pleural. Corazón de tamaño normal. No se observa derrame pericardico. Grandes vasos mediastínicos de trayecto normal. Tronco de la arteria pulmonar mide 30 mm. Linfonodos mediastínicos menores de 10 mm. Esqueleto torácico sin lesiones destructivas. Cálculo renal derecho de 7,7 mm, no obstructivo.
Impresión: Enfermedad pulmonar difusa con elementos de fibrosis, con patrón de posible UIP. Nódulos pulmonares derechos de aspecto indeterminado. Nefrolitiasis derecha no obstructiva.